Hallazgos: Tráquea y bronquios permeables, de calibre conservado. Parénquima pulmonar de estructura normal, sin focos de condensación ni nódulos. Pequeño Granuloma calcificado en el lóbulo superior izquierdo. No se observa derrame pleural. Grandes vasos de trayecto y calibre conservado. Corazón de tamaño normal. Pericardio sin alteraciones. Linfonodos hiliares y mediastínicos normales. No se observan adenopatías en las regiones cervicales, regiones supra claviculares o axilares.
Impresión: Examen sin evidencias de diseminación secundaria en el tórax.